Hallazgos: Nódulo pulmonar de 3 cm de diámetro en el segmento posterior del lóbulo superior derecho, de contorno espiculado. Nódulo de contorno irregular de 5 mm de diámetro en el segmento apicoposterior del lóbulo superior izquierdo. Nódulo subpleural de 2 mm de diámetro en el segmento apicoposterior del lóbulo superior izquierdo. Nódulos paracisurales en el lóbulo medio (5) , uno de ellos calcificado, el mayor de 7 mm de diámetro. Nódulo de 3 mm de diámetro en el segmento superior del lóbulo inferior izquierdo. Linfonodos mediastínicos paratraqueales superiores e inferiores derechos aumentados de tamaño, el mayor de aproximadamente 2.2 cm de diámetro. Linfonodos mediastínicos superiores prevasculares, el mayor por delante del tronco venoso braquiocefálico, de aproximadamente 14 mm de diámetro en el eje mayor. Linfonodo hiliar derecho aumentado de tamaño de aproximadamente 2.6 cm de diámetro. Placas pleurales calcificadas en el sector posterior y basal del hemitórax izquierdo.
Impresión: Nódulo pulmonar de aspecto neoplásico en el lóbulo superior derecho. Por su aspecto y localización impresiona mas como una lesión pulmonar primaria . Adenopatías mediastínicas. Pequeños nódulos pulmonares de naturaleza indeterminada. Nódulo calcificado de aspecto residual en el lóbulo medio.